HALLAZGOS: Vía aérea principal permeable. Engrosamiento bronquial difuso. Cambios postbulectomía en pulmón derecho, con suturas mecánicas y resección en segmentos apical del lóbulo superior derecho, lateral del lóbulo medio y superior del lóbulo inferior derecho. Enfisema paraseptal sustancial con bulas bilaterales, las mayores actualmente se ubican en el segmento ápico-posterior del lóbulo superior izquierdo con una de ellas que mide hasta 50 mm en el eje cefalocaudal. Bandas atelectásicas bibasales, que han aumentado. Resolución de de las opacidades del parénquima y vidrio esmerilado paracisural de los lóbulos superior derecho y medio. No se observan nódulos sospechosos. Leve hidroneumotórax derecho con pequeños lóculos pericisurales y subpleural. Tubo pleural en tercio medio de la cavidad pleural derecha . No se observa derrame pleural a izquierda. Corazón de tamaño normal. Pericardio sin derrame. Grandes vasos mediastínicos de calibre normal. No se observan linfonodos mayores de 10 mm. No se aprecian lesiones óseas de aspecto agresivo.
IMPRESIÓN: Leve hidroneumotórax derecho con algunos lóculos en contexto post quirúrgico reciente. Resolución de las opacidades del pulmón derecho. Resto del estudio sin cambios.